INFORME DE TC DE TÓRAX

DESCRIPCIÓN DE HALLAZGOS:
Examen técnicamente adecuado, con buena opacificación de la arteria pulmonar y sus ramas. Defectos de llene central con dilatación de arterias segmentarias y subsegmentarias, de los segmentos anterior, apical y posterior del lóbulo superior derecho, del segmento basal superior, anterior, lateral y posterior del lóbulo inferior derecho y rama subsegmentaria inferior izquierda compatible con trombos.. Tronco de la arteria pulmonar de 22 mm de diámetro. Cámaras cardiacas de tamaño conservado, con relación VD/VI < 1. Ateromatosis calcificada aórtica. Resto del grandes vasos mediastínicos sin alteraciones. No se observan adenopatías mediastínicas. Escaso derrame pleural bilateral, mayor a izquierda. No se observa derrame pericárdico. Árbol traqueo-bronquial principal permeable. Atelectasia parcial segmentaria de ambos lóbulos inferiores. No se identifican nódulos pulmonares sospechosos. Fracturas con acuñamiento de los cuerpos vertebrales de D6, D7,D8 y D11. Fracturas por aplastamiento de L2 y posiblemente de L3.

IMPRESIÓN:
Signos de tromboembolismo pulmonar segmentario y subsegmentario en ambos lóbulos inferiores y superior derecho, según lo descrito, sin signos de sobrecarga de ventrículo derecho. Fracturas con acuñamiento de los cuerpos vertebrales de D6, D7,D8 y D11. Ateromatosis calcificada aórtica